Informe de TC de tórax

Hallazgos:
Tráquea y bronquios principales permeables. Pulmones poco insuflados, lesión alargada en el segmento lateral del lóbulo medio, marginada por vidrio esmerilado, consistente con laceración pulmonar. Fenómenos hipoventilatorios en ambos lóbulos inferiores. Neumotórax derecho laminar, derrame pleural derecho de escasa cuantía. Fenómenos de impactación mucosa bronquial en basales del lóbulo inferior derecho. Corazón de tamaño normal, grandes vasos mediastino de calibre y trayecto conservados, no se demostró pseudo aneurisma ni hematoma mediastínico. Se observa indemnidad de los vasos mamarios internos a ambos lados. En hemitórax derecho se observa enfisema de partes blandas especialmente en plano muscular pectoral, y un defecto lineal de las partes blandas. Tubo de pleurostomía derecho, su extremo distal dirigido hacia vértice del hemitórax derecho. No observo lesión ósea traumática ni destructiva.

Impresión diagnóstica:
Herida penetrante torácica derecha con laceración de parénquima pulmonar en lóbulo medio, asociado a hemoneumotórax derecho de escasa cuantía, y enfisema de las partes blandas.